Tomografía computada de tórax
Descripción de hallazgos: Árbol tráqueo bronquial principal permeable. No se identifican focos de condensación, derrame pleural ni neumotórax. Nódulos pulmonares sólidos calcificados en el segmento ápico posterior del LSI (imagen 75) y segmento superior del LII (imagen 94) de aspecto benigno, sin cambios. Linfonodos intra pulmonar derecho sin variaciones. Como variante anatómica existe predominancia izquierda de la ácigos (hemiacigos) con arco venoso que desemboca al tronco venoso braquiocefálico. No se identifican adenopatías mediastínicas. No se aprecian lesiones óseas traumáticas ni destructivas. Resto sin cambios
Impresión: Examen sin evidencias de diseminación en el tórax.